TOMOGRAFÍA COMPUTADA DE TÓRAX
DESCRIPCIÓN DE HALLAZGOS: Corazón y vasos del mediastino de calibre y trayecto conservados. No observo adenopatías mediastínicas . Pulmones de volumen y arquitectura normal No observo nódulos sospechosos con áreas de consolidación ni signos de compromiso intersticial.
IMPRESIÓN: Ateromatosis aórtica.